TC de tórax
Hallazgos: Tráquea y bronquios permeables, de calibre conservado. En el parénquima pulmonar se observan al menos 17 nódulos con tamaños que varían entre 2 y 8 mm de diámetro, el mayor de ellos se ubica en el lóbulo medio. No se observan focos de condensación ni derrame pleural. Grandes vasos de trayecto y calibre conservado. Corazón aumentado de tamaño. Ateroesclerosis aórtica. Gruesas calcificaciones en el anillo de la válvula mitral. Pericardio sin alteraciones. Linfonodos hiliares y mediastínicos normales. Nódulo tiroideo izquierdo con gruesa calcificación periférica de 8 mm.
Impresión: Nódulos pulmonares bilaterales que pueden corresponder a metástasis. Ateroesclerosis aórtica. Cardiomegalia.